Informe de TC de tórax
Hallazgos: Árbol traqueo-bronquial principal permeable. No se observa focos de condensación. Nódulos pulmonares sólidos bilaterales distribución aleatoria (al menos 10), de distintos tamaños, de los que destaca, a derecha, en el segmento posterior del lóbulo superior derecho, un nódulo sólido de 12 mm que comprime parcialmente el bronquio para dicho lóbulo (Imagen 110). A izquierda, destaca un nódulo sólido de 14 mm en el segmento basal medial del lóbulo inferior izquierdo. (Imagen 243) Opacidad en vidrio esmerilado periférica en el segmento lateral de LM, inespecífica. Superficies pleurales y pericardio sin alteraciones. Corazón de tamaño normal. Grandes vasos mediastínicos de calibre y tamaño normales. Ateromatosis cálcica aortica, de vasos supraaórticos y coronaria. Adenopatías prevasculares, paratraqueales superiores e inferiores e hiliares a derecha de hasta 33 mm, dispuestas formando conglomerados, que comprimen las estructuras vasculares adyacentes. Esqueleto torácico sin lesiones traumáticas ni infiltrativas evidentes. Imágenes nodulares hipodensas bilaterales en la glándula tiroides con periferia calcificada, el mayor a izquierda de 14 mm. Pequeña hernia hiatal por deslizamiento. Nódulos renales bilaterales levemente hiperdensos, el mayor a derecha exofítico de 24 mm. Pequeño aneurisma sacular de 13 mm en arteria renal derecha.
Impresión diagnóstica: Nódulos pulmonares sólidos bilaterales compatibles con implantes secundarios. Adenopatías hiliares y mediastínicas a derecha. Ateromatosis cálcica aortocoronaria y de vasos supraorticos. Nódulos tiroideos. Hernia hiatal Nódulos renales bilaterales.